Hallazgos:
Árbol traqueo-bronquial principal permeable. Compromiso intersticial bilateral parcheado, con engrosamiento septal inter e intralobulillar, vidrio esmerilado y algunas bronquiolectasias por tracción, presenta distribución periférica y peribroncovascular, sin presencia de gradiente apicobasal, con discreto mayor compromiso de los lóbulos superiores. En cortes espiratorios se observa algunos lobulillos de atrapamiento aéreo. No se observa panal. Superficies pleurales y pericardio sin alteraciones. Corazón de tamaño normal. Ateromatosis de arterias coronarias. Grandes vasos mediastínicos de trayecto y calibre normales. Tronco de la arteria pulmonar de calibre conservado, mide 28 mm Llinfonodos mediastínicos aumentados de tamaño, el mayor a nivel subaortico mide 11 mm. Esqueleto torácico sin lesiones traumáticas ni infiltrativas evidentes.

Impresión:
Signos de enfermedad pulmonar intersticial difusa, con patrón inconsistente con UIP. Considerar entre las posibilidades diagnósticas neumonitis por hipersensibilidad. Adenopatías mediastínicas. Ateromatosis coronaria.